INFORME DE TC DE TÓRAX

HALLAZGOS:
Tráqueomegalia con pequeño divertículos. Bronquiectasias quísticas y varicosas bilaterales con mayor compromiso a derecha y en los lóbulos inferiores, en particular en el lóbulo inferior derecho en donde reemplazan casi la totalidad del parénquima. Presentan impactación mucosa y niveles líquidos en su interior. Patrón de atenuación en mosaico de perfusión bilateral extenso. Linfonodos mediastínicos aumentados de tamaño Desviación del mediastino a derecha por disminución de volumen del pulmón derecho. Grandes vasos mediastínicos de calibre normal. Leve derrame pleural izquierdo. Corazón de tamaño normal.

IMPRESIÓN:
Traqueomegalia y bronquiectasias. Enfermedad de Mounier Kuhn? Signos de sobreinfección de las bronquiectasias. Signos de bronquiolitis constrictiva (patrón en mosaico). Leve derrame pleural izquierdo.